Descripción de hallazgos: Tráquea y bronquios permeables, de calibre normal. Ya no se observa el nódulo en lóbulo medio ni la opacidad nodular basal derecha visualizada en estudio anterior. No se visualizan nódulos sospechosos. Superficies pleurales normales, sin derrame. Corazón y grandes vasos sin cambios. Linfonodos hiliares y mediastínicos de tamaño normal. Fracturas costales derechas con signos reparativos.
Impresión diagnóstica: Cambios quirúrgicos en el pulmón derecho. Sin hallazgos de diseminación secundaria.